Descripción de hallazgos:
Se obtiene contraste adecuado en la arteria pulmonar y sus ramas. Defecto de llene oclusivo total en rama subsegmentaria superior del lóbulo inferior derecho. Defecto de llene filiforme en rama interlobar derecha y tronco anterior de la arteria pulmonar derecha. Defecto parcialmente oclusivo en rama subsegmentaria lingular inferior. Defecto de llene adherido a la pared de la aurícula derecha y otro en el ostium del seno coronario. También se observa defecto de llene en vena cava inferior. Dilatación del tronco de la arteria pulmonar. Reflujo de medio de contraste hacia vena cava inferior y seno coronario. Derrame pleural bilateral. Foco de condensación en ambos lóbulos inferiores y segmento lingular inferior. Por sus características son compatibles con zonas de hemorragia o infarto secundario a tromboembolismo pulmonar. Abundantes placas ateromatosas calcificadas en aorta. Calcificación del anillo de la válvula mitral y en el plano de la válvula aórtica.

Impresión:
Tromboembolismo pulmonar. Trombo en aurícula derecha y vena cava inferior. Si bien la relación ventrículo derecho-ventrículo izquierdo es menor a uno existen otros elementos que pueden indicar sobrecarga del ventrículo derecho (dilatación de la arteria pulmonar y reflujo de medio de contraste hacia vena cava inferior y seno coronario).